INFORME DE TC DE TÓRAX

HALLAZGOS:
Tráquea y bronquios permeables. Parénquima pulmonar de estructura conservada. Opacidades de aspecto atelectásico subsegmentario basal bilateral. No se observa derrame pleural. Grandes vasos de trayecto y calibre conservado. Corazón de tamaño normal. Pericardio sin alteraciones. Linfonodos hiliares y mediastínicos normales. No se observa lesiones óseas traumáticas.

IMPRESIÓN DIAGNÓSTICA:
Opacidades de aspecto atelectásico subsegmentario bilateral. No se observan otros hallazgos.